TC de tórax

Hallazgos:
Vía aérea principal permeable. Cambios postquirúrgicos de lobectomía media. Engrosamiento septal y opacidades parenquimatosas en la periferia del lóbulo inferior derecho de similares características. Han aumentado en tamaño los nódulos pulmonares descritos en estudio previo y también han aparecido nuevos. Por ejemplo el nódulo solido de mayor tamaño ubicado en el segmento basal posterior del LID (imagen 209) mide 14 mm antes medía 11 mm. De los restantes nódulos sólidos (ej imágenes 50, 55, 60, 68, 70, 73, 86, 92, 97,112, 156, 166,167, 172 y 211), los de mayor tamaño alcanzan los 6 mm. No se identifica derrame pleural. Persiste el menor calibre de vena braquiocefálica derecha y de la cava superior. Restantes vasos mediastínicos de trayecto y calibre normal. Reservorio de quimioterapia con catéter cuyo extremo distal se ubica en vena cava superior. Corazón de tamaño normal, sin derrame pericárdico. Linfonodos mediastínicos de tamaño normal. No se observa lesiones óseas de aspecto agresivo. Esteatosis hepática difusa.

Impresión:
Nódulos pulmonares bilaterales de aspecto secundario, que han aumentado en tamaño y número. Resto sin nuevos hallazgos.